Hallazgos:
Árbol traqueo-bronquial principal permeable. Parénquima pulmonar sin imágenes de condensación. Opacidades reticulares subpleurales de ambos lóbulos superiores, inespecíficos, sin cambios. Cambios postquirúrgicos del aspecto periférico del LID. Pequeño nódulo pulmonar de 5 mm en el segmento basal posterior del LID, sin cambios. Pequeños nódulos calcificados de 2 mm. en el segmento basal lateral y basal posterior del LID, benignos. Corazón de tamaño normal. No se observa derrame pericárdico. Grandes vasos mediastínicos de trayecto y calibre normales. Placas parietales calcificadas de aorta y sus ramas coronarias y troncos supraaorticos. No se observan linfonodos mediastínicos aumentados de tamaño. No se observa derrame pleural. Esqueleto torácico sin lesiones óseas destructivas. Algunos cambios degenerativos multisegmentarios de la columna dorsal.

Impresión:
Nódulo pulmonar derecho de aspecto indeterminado, sin cambios. Densidades reticulares subpleurales de lóbulos superiores de aspecto inespecífico, sin cambios. Cambios postquirúrgicos del LID Ateromatosis aortocoronaria.